Descripción de hallazgos:
Estudio limitado por falta de insuflación y movimiento respiratorio. Vía aérea principal permeable. Engrosamiento bronquial bilateral mayor hacia las bases Opacidades parcheadas bilaterales en vidrio esmerilado de predominio basal, retículo subpleural de similar distribución y engrosamientos liso de los septos.. No se identifican bronquiectasias ni panalización. Pequeño foco de consolidación apical izquierdo. No se observa derrame pleural. Corazón de tamaño normal. Calcificaciones del plano valvular aórtico y en las arterias coronarias. Pericardio fino, sin derrame. Grandes vasos mediastínicos de trayecto y calibre normal. Calcificaciones parietales de la aorta. Tronco de la arteria pulmonar de calibre normal, mide 28 mm. Pequeña adenopatía paratraqueal inferior derecha de 13 mm. Resto de los linfonodos mediastínicos menores de 10 mm. Esqueleto torácico sin lesiones traumáticas ni destructivas. Cambios degenerativos de la columna dorsal.

Impresión:
Compromiso pulmonar intersticial bilateral, sin elementos de fibrosis. Considerar controlar una vez resuelto el episodio agudo. Adenopatía paratraqueal derecha, inespecífica. Ateromatosis aortocoronaria.